Tomografía computada de tórax
Descripción de hallazgos: Se logra adecuado contraste a nivel de arteria pulmonar y ramas segmentarias. No se observan defectos de llene sugerentes de trombos. Dilatación del tronco de la arteria pulmonar (34 mm). Cámaras cardiacas de tamaño normal, sin desviación de septo y con relación VD/VI menor a 1. Calcificaciones en territorio de arterias coronarias. Árbol tráqueo-bronquial principal permeable. Grandes vasos mediastínicos de trayecto y calibre normal. Calcificaciones en el plano valvular aórtico. Pulmones bien insuflados, sin imágenes de condensación ni nódulos. No se observa derrame pleural. No se observa linfonodos mediastínicos aumentados de tamaño. Dos nodulos solidos de 10 mm en la region mamaria izquierda, sin cambios.
Impresión: Sin evidencias de tromboembolía pulmonar. Dilatación del tronco de la arteria pulmonar.